Tomografía computada de tórax

Hallazgos:
Se compara con TAC previo del 19.11.2010. Los drenajes pleurales derechos no han cambiado de posición. El derrame pleural a derecha ha disminuido aunque persiste moderada cantidad en el seno costofrénico posterior, donde se observa burbujas en el espesor del derrame lo que sugiere un líquido de alta densidad. Además, se observan numerosos tabiques en el seno costofrénico posterior derecho. El lóbulo inferior derecho presenta una pleura visceral engrosada lo que ha impedido su reexpansión. De este modo, el derrame que ha sido drenado ha sido reemplazado por aire. En el lóbulo superior derecho han aparecido algunas opacidades nodulares centro lobulillares que impresionan corresponder a focos infecciosos. El árbol traqueo bronquial principal se observa permeable. Las estructuras vasculares y mediastínicas no presentan alteraciones. Línea venosa en vena cava superior. Cámaras cardiacas de tamaño normal.

Impresión:
Hidroneumotórax tabicado a derecha con disminución del componente de derrame en relación a control previo. Engrosamiento de la pleura visceral del lóbulo inferior derecho con falta de reexpansión de este. Pequeños focos de condensación intralobulillares en el lóbulo superior derecho compatibles con un cuadro infeccioso.